TC de tórax
Hallazgos: Árbol traqueo-bronquial principal permeable, con algunas secreciones mucosas. Nódulo sólido de 5 mm en relación a la pared posterior del bronquio principal derecho, inespecífico. Bulas apicales izquierdas de hasta 24 mm. Tenue opacidades en vidrio esmerilado subpleurales bibasales. No se identifican focos de condensación ni nódulos sospechosos de malignidad. Granulomas calcificados de hasta 3 mm. Superficies pleurales y pericardio sin alteraciones. Corazón de tamaño normal. Extensas calcificaciones de arterias coronarias. Grandes vasos mediastínicos de calibre y trayecto conservado. Calcificaciones parietales del arco aórtico. No se identifican adenopatías mediastínicas. Esqueleto torácico sin lesiones óseas traumáticas ni destructivas.
Impresión: Tenues opacidades en vidrio esmerilado bibasales, inespecíficos para neumonía COVID-19. Pequeño nódulo de 5 mm en relación a la pared posterior del bronquio principal derecho, inespecífico. Ateromatosis aortocoronaria.